Hallazgos: Se obtuvo una adecuada representación del tronco y las ramas de la arteria pulmonar con la inyección de contraste. El tronco y la arteria pulmonar es de calibre normal. Hay un defecto de llene bien delimitado, que compromete la rama segmentaria basal posterior derecha, no se observa otros defectos de llene en el territorio arterial pulmonar. No hay signos de hipertensión pulmonar ni disfunción del ventrículo derecho. La relación de diámetro entre ventrículo derecho y ventrículo izquierdo es menor a 1. La aorta torácica es de calibre normal. No hay dilatación de las arterias bronquiales. No observo alteraciones pericárdicas. En el parénquima pulmonar se observa múltiples bandas parenquimatosas bibasales, de aspecto cicatricial. Leve enfisema de distribución centrolobulillar, preferentemente en lóbulos superiores. Se observa un nódulo no calcificado de 3 mm hacia lateral del lóbulo inferior derecho.
Impresión: Tromboembolismo pulmonar a nivel segmentario. Mínimo enfisema pulmonar. Nódulo pulmonar basal derecho de aspecto indeterminado.